Tomografía computada de tórax
Hallazgos: Se logra un adecuado contraste a nivel de arteria pulmonar y sus ramas segmentarias. Se identifica un defecto endoluminal compatible con un trombo en segmento anteromedial del LII. Falta de opacificación de la vena braquio cefálica izquierda y tercio proximal de la subclavia ipsilateral, con paso del medio de contraste hacia colaterales vertebrales, vena ácigos y vena cava superior. El tronco venoso derecho se ve estenotico en su origen, rodeado de tejido probablemente fibroso. La vena cava superior se ve permeable. La arteria pulmonar a nivel de su tercio medio, a 16 mm de su bifurcación presenta un área de leve disminución de calibre que alcanza los 14 mm, no determinando una estenosis significativa. La relación ventrículo derecho - ventrículo izquierdo es menor a 1 y no se observa desviación del tabique interventricular hacia la izquierda. Aorta torácica, troncos supraaórticos de calibre normal y permeables. Corazón de tamaño normal. Imagen hipodensa endoluminal de 13 mm. en orejuela derecha. Engrosamiento difuso irregular del pericardio asociado a leve derrame. Árbol traqueo bronquial principal de calibre normal y permeable. Pulmones bien insuflados, sin imágenes de condensación. Pequeñas bandas atelectásicas subsegmentarias basales posteriores bilaterales. No se observa derrame pleural ni neumotórax. Catéter venoso central derecho con extremo distal en vena braquio cefálica ipsi lateral. Esternotomia quirúrgica, bien alineada, con alambre de ceclaje continuos. Desfibrilador implantable subcutáneo con extremos distales, tercio superior paraesternal izquierdo y tercio inferior posterior izquierdo. Electrodos de estimulacion epicárdica. No se observa linfonodos mediastínicos mayores de 10 mm.
Impresión diagnóstica: Tromboembolismo segmentario del LII. Signos de estenosis de ambas venas braquio cefálicas mayor a izquierda, y trombosis tercio proximal de la vena subclavia izquierda. Trombo endocavitario en orejuela derecha.